TC de tórax
Descripción de hallazgos: Árbol traqueo-bronquial principal permeable, con algunas calcificaciones en las paredes de los bronquios principales. Pulmones sin imágenes de condensación. No se observan nódulos sospechosos. Placa pleural en el lado derecho en relación a la región posterior y con placa pleural izquierda hacía anterior, calcificadas. Ateromatosis aortica. Grandes vasos mediastínicos de trayecto y calibre normales. Corazón de tamaño normal. Pericardio sin alteraciones. No se observan linfonodos mediastínicos aumentados de tamaño. Engrosamiento del aspecto anterior del arco costal posterior de la 3° y 4° costilla derecha de aspecto secuelar. Espondilosis multisegmentaria dorsal.
Impresión: Examen sin evidencia de diseminación torácica de la enfermedad de base. Ateromatosis aórtica y coronaria.